TC de tórax
Descripción de hallazgos: Árbol traqueo bronquial principal permeable, con algunas secreciones en el lumen de la tráquea y bronquios fuentes. Leve engrosamiento de las paredes bronquiales bilateral. Bronquiectasias aisladas en el LID. Enfisema de predominio centrolobulillar, mayor en lóbulos superiores. Opacidades nodulares centrolobulillares en vidrio esmerilado mal definidas, en el LID. Signos de disminución de volumen del lóbulo inferior derecho. Pequeña calcificación alargada periférica de 5 mm en el segmento superior del LII, inespecífica. Derrame pleural laminar a derecha, asociado a atelectasia pasiva basal. Neumotórax laminar derecho. Tubo de drenaje ingresando por la pared lateral torácica, con extremo distal en la cisura menor. Corazón de tamaño normal, con derrame pericárdico leve. Calcificaciones de las arterias coronarias. Electrodos epicárdicos bien situados. Vasos mediastínicos de calibre conservado, con calcificaciones parietales aórticas. No se observan linfonodos mediastínicos mayores a 10 mm. Mínima cantidad de líquido en el mediastino anterior, asociado a algunas burbujas de gas, que impresionan en contexto postquirúrgico. Suturas metálicas de esternotomía bien alineadas. Electrodos epicárdicos. Extenso enfisema de partes blandas del hemitórax derecho, brazo y región cervical derecha.
Impresión: Mínimos neumotórax derecho y neumomediastino, asociados a extenso enfisema de las partes blandas del hemitórax derecho. Opacidades nodulares centrolobulillares basales derechas, que pueden corresponder ser de origen inflamatorio - infeccioso. Enfisema pulmonar. Bronquiectasias aisladas en LID. Derrame pleural derecho laminar y derrame pericárdico leve. Ateromatosis aórtica y de arterias coronarias.